Hallazgos:
Leve estenosis de la tráquea subglótica, con buen calibre a distal. Bronquios principales permeables. Pulmones poco insuflados, opacidad hipo ventilatoria basal posterior bilateral, la cual revierte al adquirir en prono. No se demostró nódulos pulmonares sospechosos. Pleura y pericardio sin alteraciones. Aorta torácica de calibre normal, el tronco de arteria pulmonar se ve dilatado a 35 mm. No hay adenopatías hiliares ni mediastínicas. En esqueleto torácico no observo lesiones destructivas. Pleura y pericardio sin alteraciones.

Impresión:
No se demostró evidencia de diseminación torácica. Leve estenosis traqueal. Signos de hipertensión pulmonar.